TC de tórax
Descripción de hallazgos: Cáncer de vesícula biliar de quimioterapia, último examen para comparar de abril de 2019. Hallazgos. Vía aérea principal permeable. Bronquiectasias cilíndricas en el lóbulo inferior izquierdo, con algunas impactaciones mucosas. No se observa focos de condensación ni nódulos pulmonares, tampoco derrame pleural. Grandes vasos mediastínicos permeables y de calibre conservado. Corazón de tamaño normal, no se observa derrame pericárdico. Tiroides aumentada de tamaño, con nódulos bilaterales, destacando un nódulo heterogéneo en el lóbulo izquierdo de aproximadamente 38 mm, con extensión al mediastino superior. No se observaron adenopatías. Sin lesiones óseas de carácter agresivo.
Impresión: Sin evidencia diseminación torácica. Bocio nodular endotorácico. Bronquiectasias en el lóbulo inferior izquierdo.